Hallazgos: Árbol traqueo-bronquial principal permeable. Parénquima pulmonar sin imágenes de condensación. Pequeños nódulos de 4 mm en el segmento anterior del LSD (imagen 56) y de 3 mm el segmento basal lateral de LID (imagen 92) Corazón de tamaño normal. No se observa derrame pericárdico. Grandes vasos mediastínicos de trayecto y calibre normales. Placas parietales calcificadas de la aorta, sus ramas coronarias y troncos supraaórticos. Linfonodos mediastínicos de tamaño normal. No se observa derrame pleural. Esqueleto torácico sin lesiones destructivas. Cambios degenerativos multisegmentarios de la columna dorsal. Nódulo sólido suprarrenal izquierdo de 20 mm.
Impresión: Pequeños nódulos pulmonares derechos de naturaleza indeterminada. Ateromatosis aortocoronaria y de troncos supraaórticos. Nódulo suprarrenal izquierdo.